TC de tórax
Descripción de hallazgos: Leve diminución de tamaño de la masa hiliar derecha de modo que el bronquio lobar medio se ha repermeabilizado. Focos de condensación periféricos en ambos lóbulos inferiores, asociados a algunos septos interlobulillares engrosados y densidades centrolobulillares. Tráquea y bronquios principales permeables. Estructuras vasculares mediastínicas de trayecto y calibre normales. Placas calcificadas en las paredes aórticas. No se observa linfonodos mediastínicos aumentados de tamaño Han aparecido nuevas lesiones líticas costales, esternales y en vértebras dorsales.
Impresión: Las opacidades pulmonares descritas son compatibles con focos infecciosos. Leve disminución de tamaño de la masa hiliar derecha con permeabilización del bronquio lobar medio. Progresión de las lesiones líticas óseas.